TOMOGRAFÍA COMPUTADA DE TÓRAX

HALLAZGOS:
Árbol tráqueo-bronquial principal permeable. Grandes vasos mediastínicos de trayecto y calibre normal. Pulmones bien insuflados, sin imágenes de condensación ni nódulos. No se observa derrame pleural. No se observan linfonodos mediastínicos aumentados de tamaño. Corazón de tamaño aumentado. En la pared torácica derecha, a nivel del arco anterior de la séptima costilla se observa una masa de partes blandas, ovalada, que mide 31 x 20 x 34 mm, que realza intensamente tras la administración del medio de contraste y que infiltra la costilla mencionada.

IMPRESIÓN:
Tumor de de la pared costal derecha, que impresiona infiltrar la séptima costilla. Se sugiere estudio histologico.